TC de tórax

Hallazgos:
Vía aérea central permeable. Pequeños nodulos pulmonares bilaterales menores de 4 mm de diámetro de naturaleza indeterminada (LSI: imagen 52, 99; LII: imagen 123; LSD: imagen 71). No se observa derrame pleural ni neumotórax. Grandes vasos mediastínicos de trayecto y calibre normales. Corazón de tamaño normal. No se observa derrame pericárdico. No se observan linfonodos mediastínicos mayores de 10 mm. se observa un pequeño linfonodo de 5 mm paracardìaco derecho. Imagen focal esclerotica en el cuerpo vertebral de D1 de 10 mm de diámetro, de aspecto inespecifico.

Impresión diagnóstica:
Pequeños nodulos pulmonares de naturaleza indeterminada.